TC de tórax

Antecedentes:
Neumonía complicada. Obs derrame pleural tabicado.

Hallazgos:
Tráquea y bronquios permeables. Engrosamiento difuso de paredes bronquiales. Extensa opacidad de condensación y vidrio esmerilado en el lóbulo superior derecho. Condensación excavada en el segmento basal anterior derecho y condensaciones nodulares también con signos de excavación en el lóbulo superior izquierdo. No se observa derrame pleural. Aorta torácica y arteria pulmonar de calibre conservado. Corazón de tamaño normal. Linfonodos mediastínicos levemente aumentados de tamaño. Linfonodos cervicales inferiores derechos levemente aumentados de tamaño. Estructura ósea sin lesiones destructivas o infiltrativas

Impresión:
Compatible con neumonía multifocal con signos de excavación en el lóbulo inferior derecho y superior izquierdo.